Informe de TC de tórax
Hallazgos: Vía aérea principal permeable. Focos de condensación periféricos de densidad heterogénea, que comprometen parte del lóbulo superior y del lóbulo inferior derechos, asociados a opacidades en vidrio esmerilado y patrón en “empedrado” en el parénquima adyacente. Leve derrame pleural derecho, con algunas áreas de mayor densidad en su espesor. No se observa neumotórax. Grandes vasos mediastínicos de trayecto y calibre normal, permeables. Corazón de tamaño normal. No se observa derrame pericárdico. Linfonodos mediastínicos e hiliares de tamaño normal. Fractura costal conminuta del quinto arco posterior derecho y fractura marginal de tercera costilla. Trayecto lineal de gas que se extiende desde la región dorsal derecha hacia anterior hasta la región cervical. Cuerpo extraño de densidad metálica alojado en el plano muscular de la región medial del brazo derecho.
Impresión diagnóstica: Hallazgos compatibles con focos contuso-hemorrágicos pulmonares derechos. Leve hemotórax derecho. Fractura conminuta del quinto arco costal derecho y marginal de la tercera. Trayecto enfisematoso de las partes blandas de la pared torácica y cervical derecha, asociado a cuerpo extraño metálico en plano muscular del brazo derecho.